Hallazgos: Vía aérea principal permeable, con secreciones en el lumen de la tráquea. Se ha resuelto la opacidad en vidrio esmerilado del lóbulo superior derecho. No se observa focos de condensación. Tampoco derrame pleural ni neumotórax. Pequeñas opacidades pulmonares subpleurales en língula y segmento basal lateral del lóbulo inferior derecho, de leve menor tamaño. Grandes vasos mediastínicos de calibre normal. Esófago distendido, con contenido líquido. Corazón de tamaño normal, no se observa derrame pericárdico. No se identifican adenopatías. Catéter central inserción periférica derecho con extremo distal en vena cava superior. Sin lesiones óseas de carácter agresivo.